HALLAZGOS:
Tronco de la arteria pulmonar de calibre normal. Se obtuvo moderado contraste de la arteria pulmonar, que en el tronco alcanza una densidad de 215 UH. No se observan defectos de llene sugerentes de tromboembolismo pulmonar. Aorta permeable de calibre normal. Corazón de tamaño normal. No se observa derrame pericárdico. Linfonodos mediastinicos discretamente aumentados de tamaño, particularmente subcarinales. Tráquea y bronquios principales permeables. Se observa opacidad en vidrio esmerilado difuso en ambos campos pulmonares, asociado a pequeñas imágenes aéreas que impresionan corresponder a enfisema. No se observan focos de condensación ni masas pulmonares. Derrame pleural bilateral leve, mayor a derecha. Tubo endotraqueal a 6 cm. de la carina aproximadamente.

IMPRESIÓN:
Examen negativo para tromboembolismo pulmonar. Enfermedad pulmonar difusa con patron en vidrio esmerilado. Considerar infección viral o por germen oportunista como primera posibilidad. Derrame pleural bilateral leve.